INFORME DE TC DE TÓRAX
HALLAZGOS: Aorta Válvula aórtica con calcificación severa de las valvas las que se encuentran levemente engrosadas. Placas ateromatosas calcificadas en aorta torácica, de escasa cuantía en porción ascendente. El compromiso ateromatoso predomina en el arco y porción descendente. En aorta abdominal también se observa la presencia de placas ateromatosas cuantía sin determinar estenosis significativa. Mediciones de raíz aortica: - Anillo valvular aórtico: diámetros de 27 x 21 mm, perímetro de 7.66 cm y área 4,1 cm 2.. - Región sinusal: 30,6 x 32,7 mm altura de los senos de 14 mm - Unión sinotubular: 26,3 x 27,3 mm - Aorta ascendente proximal: 30,1 x 31,8 mm El nacimiento de arterias coronarias es normal. Distancia arteria coronaria izquierda - plano valvular: 16 mm. Distancia arteria coronaria derecha - plano valvular: 10 mm. Ángulo de mejor proyección de trabajo: RAO 5 ° , Cau 2°. Vasos supraaórticos Troncos supraaórticos permeables. Nacimiento común del tronco braquiocefálico derecho con carótida común izquierda. Placas de ateroma calcificadas en el origen de los vasos supraaórticos , que no determinan estenosis significativa. Vasos infradiafragmáticos En el origen del tronco celíaco se observa una estenosis por placa de ateroma hipodensa, de aproximadamente un 90%. En el origen de la arteria mesentérica superior se observa una placa de ateroma calcificado, que no produce oclusión significativa. Vasos Iliofemorales En el eje ilio femoral derecho el diámetro mínimo es de 7,9 mm a nivel de la arteria femoral común, la cual presenta una pequeña placa calcificada, sin identificar estenosis significativas. La arteria ilíaca externa presenta algunas placas ateromatosas calcificadas que no determinan estenosis relevantes. Entre la aorta infrarrenal ilíaca izquierda existe tortuosidad significativa. El diámetro mínimo en el eje ilio femoral izquierdo es de 7,9 mm en segmento femoral común. No se identifican placas calcificadas parietales, ni tampoco áreas de estenosis. Otros hallazgos: Lóbulo tiroideo izquierdo aumentado de tamaño con un segmento intratorácico. Corazón de tamaño aumentado. No se observan trombos intracavitarios. Vía aérea principal permeable. No se observan focos de condensación ni nódulos pulmonares sospechosos. No se identifica derrame pleural. Grandes vasos mediastínicos de calibre conservado. Tronco de la arteria pulmonar de calibre normal, mide 29 mm. En territorio vascular pulmonar no se observan evidentes defectos de llene que sugieran trombos. No se identifica adenopatías mediastínicas. Hígado de tamaño normal, sin lesiones focales. Páncreas, bazo y glándulas suprarrenales normales. Riñones de forma, tamaño y grosor parenquimatoso normales. Quistes renales izquierdos de hasta 18 mm Vejiga poco distendida, de contenido homogéneo. Pequeña hernia hiatal por deslizamiento. En el resto del tubo digestivo no se observan engrosamientos parietales o dilatación patológicas. Esqueleto axial y apendicular evaluables sin lesiones traumáticas o infiltrativas evidentes. Espondilosis multisegmentaria y cambios degenerativos más acentuados en cadera derecha.
IMPRESIÓN: Ateromatosis de arterias coronarias, aorta, origen de vasos supraaórticos y arterias ilíacas. Accesos vasculares iliaco-femorales de amplitud adecuada, moderadamente tortuoso a izquierda Estenosis en el origen del tronco celíaco. Bocio intratorácico. Pequeña hernia hiatal por deslizamiento.